Informe de TC de tórax
Descripción de hallazgos: Lobectomía inferior izquierda. No se observa signos de recidiva a nivel del muñón. Leve enfisema paraseptal y centrolobulillar de ambos lóbulos superiores. No se observan focos de condensación, neomotórax ni derrame. Algunas opacidades lineales parenquimatosas de aspecto atelectásico en la base pulmonar izquierda. Nódulo calcificado de 3 mm apical izquierdo. Vasos mediastínicos de trayecto y calibre normal.. No se observa linfonodos mediastínicos aumentados de tamaño. Corazón de tamaño normal. Aorta con calcificaciones parietales. Cambios degenerativos de columna dorsal.
Impresión diagnóstica: Lobectomía inferior izquierda. Enfisema paraseptal en ambos lóbulos superiores. Ateromatosis aórtica.